TC de tórax

Antecedentes clínicos de Ca cérvico-uterino en control. Se dispone de tomografía computada previa del 20 de septiembre del 2017 para comparar. Hallazgos Tráquea y bronquios de calibre normal, permeables. Persisten bandas retractiles pleuropulmonares en lóbulo superior e inferior izquierdos, asociado a bronquiectasias y múltiples granulomas calcificados de aspecto cicatricial. Granulomas calcificados pulmonares derechos. No se han agregado lesiones nodulares pulmonares ni áreas de condensación. Leve enfisema paraseptal sin cambios. Rebordes pleurales lisos, sin evidencia de derrame. Corazón de tamaño normal. Arteria pulmonar calibre conservado. Aorta de calibre y trayecto normal, con placas de ateroma calcificadas en las paredes. Vena cava superior permeable. Tronco vasculares supraaórticos con pequeñas calcificaciones en origen de la arteria subclavia izquierda que no determinan estenosis significativas. No hay evidencias variación respecto del control previo. No se han agregado adenopatías en mediastino. Persisten cambios degenerativos de la columna dorsal. No se han agregado lesiones óseas.

Impresión:
Control Ca cérvico-uterino. Examen sin evidencias de diseminación al tórax. Lesiones de aspecto cicatricial en el LSI.